Descripción de hallazgos: Árbol traqueo-bronquial principal permeable. Condensación de los segmentos basales del lóbulo inferior izquierdo. No se identifican nódulos mayores de 6 mm. Leve derrame pleural izquierdo. Pericardio sin alteraciones. Corazón de tamaño normal. Grandes vasos mediastínicos de trayecto y calibre normales. No se observan linfonodos mediastínicos aumentados de tamaño. Esqueleto torácico sin lesiones traumáticas ni infiltrativas evidentes.
Impresión: Leve derrame pleural izquierdo.